TC DE TÓRAX
HALLAZGOS: Arbol traqueo-bronquial principal permeable. Parénquima pulmonar sin imágenes de condensación ni nódulos. No se observan linfonodos mediastínicos aumentados de tamaño. Corazón de tamaño normal. Epicardio sin alteraciones. Grandes vasos mediastínicos son de trayecto y calibre normal. Calcificaciones parietales de aorta y coronarias. No se observa derrame pleural. Esqueleto torácico sin evidencias de lesión destructiva. Lesión focal hipodensa de 11 mm en el segmento II hepático, de aspecto indeterminado.
IMPRESIÓN DIAGNÓSTICA: Pequeña lesión hepática.